TC de tórax

Descripción de hallazgos:
Dilatación aneurismática de arco aórtico y aorta descendente con flap de disección que se inicia inmediatamente distal a la emergencia de la arteria subclavia izquierda y que se extiende hacia la aorta abdominal, sin signos de rotura. Troncos arteriales supraaórticos de calibre normal, sin flap de disección. Tronco de la arteria pulmonar es de calibre conservado. Corazón de tamaño normal. No se identifican linfonodos mediastínicos aumentados de tamaño. Resto del examen sin cambios.

Impresión:
Dilatación aneurismática de arco aórtico y aorta descendente, con disección aórtica Stanford B.